TC de tórax

Hallazgos:
Artefacto de movimiento que limita la evaluación del examen. Examen técnicamente adecuado con adecuada opacificación de la arteria pulmonar y sus ramas. No se observan defectos de llene en las ramas de arteria pulmonar compatibles con trombos. Corazón de tamaño normal con relación VD/ VI menor a 1. Tronco de la arteria pulmonar de 33 mm de diámetro. Grandes vasos mediastínicos de trayecto y calibre conservado. Pequeña cantidad líquido pericárdico. Ateromatosis calcificada aórtica y elongación de vasos supraaórticos. No se observa derrame pleural. No se identifica linfonodos mediastínicos aumentados de tamaño. Linfonodos mediastínicos calcificados. Tráquea y bronquios principales permeables. No se observan imágenes de condensación. Nódulo sólido de 6 mm en el segmento superior del lóbuo inferior derecho. Atelectasias subsegmentarias en língula, lóbulo medio y lóbulos inferiores. Esqueleto torácico sin lesiones óseas traumáticas ni destructivas. Filtro de vena cava inferior infrarrenal parcialmente visible.

Impresión:
Examen sin evidencia de tromboembolismo pulmonar. Dilatación del tronco de arteria pulmonar. Ateromatosis aórtica. Nódulo sólido del lóbulo inferior derecho de naturaleza indeterminada.